TOMOGRAFÍA COMPUTADA DE TÓRAX

DESCRIPCIÓN DE HALLAZGOS:
Árbol traqueo-bronquial principal permeable. Tubo endotraqueal con su extremo a 20 mm de la carina. Opacidades en vidrio esmerilado bilaterales, de predominio peribroncovascular y en zonas dependientes, con focos de condensación a este último nivel. Enfisema paraseptal de predominio en lóbulos superiores. Defectos de llene sugerentes de trombos en rama arterial segmentaria del segmento basal anterior y subsegmentaria del segmento basal posterior del LID. Derrame pleural laminar bilateral. Corazón de tamaño normal. No se observa derrame pericárdico. Adenopatías prevasculares de hasta 14 mm y paraaórticas de hasta 11 mm Esqueleto torácico sin lesiones.

IMPRESIÓN:
Opacidades en vidrio esmerilado bilaterales que impresionan presentarse en el contexto de SDRA. No es posible descartar enfermedad pulmonar difusa preexistente. Enfisema pulmonar paraseptal. Defectos de llene sugerentes de trombos en ramas arteriales segmentaria y subsegmentaria del LID. Derrame pleural laminar bilateral.